HALLAZGOS: Traquea y bronquios principales permeables. Calcificación parietal de ramas bronquiales principales y segmentarias. Persiste de similar tamaño y características nódulo en segmento posterior del LSD en vidrio esmerilado con broncograma en su interior. Mide 9 mm. No hay condensaciones. Banda atelectásica a nivel lingular y basal izquierda. No se visualiza linfonodos mediastínicos aumentados de tamaño. Persiste aumento de calibre de arteria pulmonar. Corazón de tamaño normal. No hay derrame pericardio.
IMPRESIÓN DIAGNÓSTICA: Nódulo pulmonar derecho sospechoso de lesión neoplásica, estable en tamaño. Signos de hipertensión pulmonar.